TOMOGRAFÍA COMPUTADA DE TÓRAX
DESCRIPCIÓN DE HALLAZGOS: Árbol tráqueo-bronquial principal permeable. Grandes vasos mediastínicos de trayecto y calibre normal. Opacidades parcheadas en vidrio esmerilado bilaterales asociada a nódulos con configuración en árbol en brote de predominio en lóbulos superiores Enfisema centrolobulillar de predominio en lóbulos superiores. No se observa derrame pleural. No se observa linfonodos mediastínicos aumentados de tamaño. Corazón de tamaño normal. Tiroides aumentado de tamaño con nódulos hipodensos, el mayor a derecho de 8 mm.
IMPRESIÓN: Los hallazgos descritos en parénquima pulmonar son compatibles con proceso infeccioso de la vía aérea distal. Enfisema pulmonar. Bocio nodular